Informe de TC de tórax
Descripción de hallazgos: Árbol tráqueo-bronquial principal permeable. Grandes vasos mediastínicos de trayecto y calibre normal. Nódulo sólido bien definido de 5 mm en la cisura mayor izquierda. Quiste aéreo de 6 mm de aspecto enfisematoso en el segmento basal lateral del LID. No se observa derrame pleural. No se observa linfonodos mediastínicos aumentados de tamaño. Corazón de tamaño normal.
Impresión: Examen sin hallazgos significativos.